Informe de TC de tórax

Descripción de hallazgos:
Examen técnicamente limitado, adquirido predominantemente en espiración (paciente sedada). Árbol tráqueo-bronquial principal permeable. Grandes vasos mediastínicos de trayecto y calibre normal. No se observa focos de condensación ni nódulos pulmonares sospechosos. Opacidades pulmonares periféricas en las bases, posiblemente por fenómenos hipoventilatorios. No se observa derrame pleural. No se observa linfonodos mediastínicos aumentados de tamaño. Corazón de tamaño normal.